Tomografía computada de tórax

Hallazgos:
Tráquea y bronquios principales permeables, de calibre normal. Parénquima pulmonar presenta múltiples imágenes con patrón de condensación de predominio en los lóbulos superiores de ambos pulmones y en el lóbulo medio derecho, bien delimitadas y nodulares, una de ellas con cavitacion central (LSD). Se identifica atelectasia y algunos nodulos de forma irregular en el lóbulo inferior derecho. Leve derrame pleural bilateral. Grandes vasos de trayecto normal. La aorta descendente mide 30 mm y la descendente 24 mm. El tronco de la arteria pulmonar mide 26 mm. Corazón de tamaño normal. Pericardio sin alteraciones. Aorta con calcificaciones parietales. Linfonodos mediastínicos, hiliares y parietales normales. En cortes abdominales se advierte contenido vesicular hiperdenso.

Impresión diagnóstica:
Múltiples focos de condensación nodulares, uno de ellos con cavitación central, entre los diagnosticos diferenciales considerar infeccion por hongos, vasculitis, entre otras posibilidades. Contenido vesicular puede corresponder a barro o litiaisis. Ateromatosis aórtica. Derrame pleural leve bilateral. Atelectasia basal derecha.